HALLAZGOS: Tráquea y bronquios principales permeables. En el parénquima pulmonar se observa un aumento difuso de densidad, de predominio centrolobulillar en ambos pulmones asociado a engrosamiento liso de septos interlobulillares y de paredes bronquiales, compatible con edema pulmonar. Leve condensación subpleural basal posterior y leve derrame pleural. Corazón aumentado de tamaño. Ateromatosis aórtica y de arterias coronarias. Electrodos marcapaso con extremo en ventrículo derecho, aurícula derecha y pared libre del ventrículo izquierdo a través del seno coronario. Aumento de diámetro del tronco de la arteria pulmonar. Leve derrame pericárdico. Linfonodos mediastínicos aumentados de tamaño, posiblemente reactivos.
IMPRESIÓN: Cardiomegalia. Hallazgos compatibles con edema pulmonar. Leve derrame pleural bilateral. Ateromatosis aórtica y de arterias coronarias. No se observan hallazgos sugerentes de una neoplasia intratorácica.